Tomografía computada de tórax

Hallazgos:
Arbol tráqueo-bronquial principal permeable. Engrosamiento de las paredes bronquiales, en ambos lóbulos inferiores. Bronquiectasias y bandas densas lineales en ambos lóbulos superiores, con leve engrosamiento pleural, de aspecto cicatricial. Pequeños quistes de aspecto enfisematoso en el lóbulo superior e inferior izquierdo. Bronquiectasias cilíndricas en lóbulo medio, algunas de las cuales presentan impactaciones mucosas. Opacidades mal definidas centrolobulillares y escasas imágenes en árbol en brote en el mismo lóbulo Atelectasias subsegmentarias bibasales. No se observan focos de condensación. No se observa derrame pleural. Corazón de tamaño normal. Pericardio sin alteraciones. Grandes vasos mediastínicos de trayecto y calibre conservado. No se observan linfonodos mediastínicos mayores a 10 mm. Lesión lítica de aspecto no agresivo en el cuerpo vertebral C7, de 5 mm.

Impresión diagnóstica:
Cambios cicatriciales apicales. Bronquiectasias con impactación mucosa y signos de bronquiolitis infecciosa en el lóbulo medio . Ateromatosis aórtica.